Tomografía computada de tórax

Descripción de hallazgos:
Vía aérea principal permeable. No se observa condensaciones, nódulos sospechosos ni derrame pleural. Grandes vasos mediastínicos permeables y de calibre normal. Calcificaciones parietales aórticas. Corazón de tamaño normal, no se observa derrame pericárdico. Muy pequeña hernia hiatal por deslizamiento. No se observa adenopatías mediastínicas. Sin lesiones óseas de carácter agresivo.

Impresión:
Pequeña hernia hiatal.